TOMOGRAFÍA COMPUTADA DE TÓRAX

HALLAZGOS:
Árbol traqueo-bronquial principal permeable. No se observa imágenes de condensación ni nódulos. Superficies pleurales y pericardio sin alteraciones. Corazón de tamaño normal. Grandes vasos mediastínicos de trayecto y calibre normales. No se observan linfonodos mediastínicos aumentados de tamaño. Fracturas conminutas del tercio superior e inferior del cuerpo del esternón sin desplazamiento significativo de los segmentos óseos aunque con leve angulación, fracturas de rasgo transverso del segundo arco costal anterior derecho no desplazada, de los arcos anteriores izquierdos 2º al 5º no desplazadas y del décimo arco costal posterior derecho, esta última con signos de consolidación en evolución. Tiroides aumentada de tamaño, con nódulos bilaterales. Pequeña hernia hiatal por desplazamiento.

IMPRESIÓN DIAGNÓSTICA:
Fracturas del cuerpo esternal y costales bilaterales, según lo descrito. Bocio nodular. Hernia hiatal.